TOMOGRAFÍA COMPUTADA DE TÓRAX

HALLAZGOS:
Árbol traqueo-bronquial principal permeable. Pulmones adecuadamente insuflados, sin imágenes de condensación. Pequeños nódulos pulmonares: en la língula ( 3 mm - imagen 74), y en el segmento anteromedial del LII ( 4 mm - imagen 111), permanecen estables y no se identifican nuevos nódulos. Superficies pleurales y pericardio sin alteraciones. Corazón de tamaño normal. Grandes vasos mediastínicos de trayecto y calibre normales. Se observa tronco venoso izquierdo de pequeño calibre y flujo colateral venoso a través de mediastino y perivertebral hacia la vena ácigos. No se observan linfonodos mediastínicos mayores de 10 mm. Esqueleto torácico sin lesiones traumáticas ni infiltrativas evidentes.

IMPRESIÓN:
Nódulos pulmonares estables. Estenosis de tronco venoso izquierdo.